TC de tórax
Hallazgos: El tronco de la arteria pulmonar es de calibre normal, y no se demuestran defectos que sugieran presencia de trombos en las ramas intrapulmonares. Gruesas bandas parenquimatosas en ambos lóbulos superiores, con retracción del parénquima adyacente. Bronquiectasia y algunas calcificaciones en el segmento superior del lóbulo inferior derecho, de aspecto cicatricial. No observo derrame pleural. No observo neumotórax.
Impresión diagnóstica: Sin evidencias de tromboembolismo pulmonar actual. Opacidades pulmonares de aspecto cicatricial en ambos vértices pulmonares y segmento superior del lóbulo inferior derecho, sugerente de enfermedad granulomatosa antigua.